TC DE TÓRAX
HALLAZGOS: Examen técnicamente adecuado, con buena opacificación de la arteria pulmonar y sus ramas principales, no se observa defectos de llene en el árbol arterial pulmonar compatibles con trombos. Tronco de la arteria pulmonar mide 23 mm de diámetro. Resto grandes vasos mediastínicos de trayecto y calibre normal. Leve ateromatosis aórtica parcialmente calcificada. Cámaras cardiacas de tamaño conservado, con relación VD/VI < 1. Se ha resuelto el derrame pericárdico. Menor tamaño de la adenopatía paratraqueal inferior derecha, actualmente mide menos de 10 mm. Superficies pleurales sin alteraciones. Árbol traqueo-bronquial principal permeable. Significativa menor extensión y densidad de los múltiples focos neumónicos bilaterales, con menor tamaño de las condensaciones de ambos lóbulos inferiores y algunas bandas retráctiles con leve distorsión de la arquitectura. Esqueleto torácico sin lesiones de aspecto agresivo, con cambios degenerativos ya conocidos. Colecistolitiasis, hernia hiatal y divertículos de colon no complicados, sin cambios.
IMPRESIÓN: Sin evidencia de tromboembolismo pulmonar. Significativa menor extensión y densidad del compromiso pulmonar bilateral, con persistencia de algunos focos de condensación con signos de organización. Resolución casi completa del derrame pericárdico y de las adenopatías mediastínicas. Resto sin cambios.